Tomografía computada de tórax
Antecedentes clínicos de observación neumonía. Hallazgos. Hipoinsuflación pulmonar. Tráquea y bronquios de calibre normal, permeables. Engrosamiento intersticial periférico difuso y central basal de aspecto congestivo. Leve derrame pleural bilateral. Atelectasias en segmento basal posterior de ambos lóbulos inferiores. No observo foco de condensación. Corazón de tamaño normal. No hay derrame pericárdico. Calcificaciones severas del anillo valvular mitral. Algunas calcificaciones en arterias coronarias. Arteria pulmonar de calibre normal. Aorta de calibre y trayecto normal, con placas de ateroma calcificadas en el cayado. No se identifican adenopatías en mediastino. Importante aumento de volumen de las partes blandas periarticulares de hombro izquierdo. Fractura en el margen inferior de la glenoides ipsilateral. Distensión articular y engrosamiento sinovial glenohumeral, con fenómenos de vacío. Leve derrame articular gleno humeral derecho. Cambios degenerativos de la columna dorsal.
Impresión diagnóstica: Signos de edema pulmonar. Leve derrame pleural bilateral con bandas atelectásicas subsegmentaria bibasales. Ateromatosis aortocoronaria. Importante calcificación del anillo valvular mitral. Fractura de la glenoides inferior izquierda. Importante derrame articular y edema de las partes blandas periarticular del hombro izquierdo.